TC DE TÓRAX
HALLAZGOS: Árbol traqueo-bronquial principal permeable. Se ha resuelto el foco de condensación del LID. No se observa nódulos pulmonares. Material de sutura en la periferia del lóbulo inferior derecho. Bronquiectasias cilíndricas, calcificaciones y disminución de volumen los segmentos apical y posterior del lóbulo superior derecho, de aspecto residual. Superficies pleurales y pericardio sin alteraciones. Corazón de tamaño normal. Grandes vasos mediastínicos permeables. No se observa adenopatías mediastínicas ni axilares. Linfonodo hiliar derecho levemente aumentado de tamaño, de 9 mm. Calcificación en linfonodo subcarinal. Esqueleto torácico sin lesiones traumáticas ni destructivas.
IMPRESIÓN DIAGNÓSTICA: Resolución del foco de consolidación del LID y de las adenopatías. Cambios de aspecto secuelar en el lóbulo superior derecho.